INFORME DE TC DE TÓRAX
HALLAZGOS: Árbol traqueobronquial principal permeable. No se identifican focos de condensación. Persisten las opacidades reticulares finas difusas, engrosamiento septal de densidades micronodulares y nódulos pulmonares bilaterales, sin cambios significativo respecto al examen previo. En particular, el nódulo dominante en el segmento lingular inferior mide 17 x 17 mm, sin cambios. Bandas atelectásicas subsegmentarias bibasales. Superficies pleurales sin alteraciones. Corazón aumentado de tamaño. Pericardio sin alteraciones. Grandes vasos mediastínicos de trayecto y calibre conservados. Placas de ateroma calcificadas del arco aórtico. No se identifican linfonodos mediastínicos aumentados de tamaño. Esqueleto torácico sin lesiones destructivas. Reservorio subcutáneo en pared superior izquierda, catéter con extremo en VCS.
IMPRESIÓN: Control de neoplasia pulmonar diseminada, sin cambios significativos respecto al estudio previo.